TC de tórax

Descripción de hallazgos:
Artefacto por movimiento respiratorio. Vía aérea principal permeable. Tubo traqueal a 17 mm de la carina. Leve dilatación bronquial cilíndrica difusa. Ha aumentado el derrame pleural bilateral, actualmente moderado, mayor a derecha, con densidad de agua y sin signos de loculación. Similar extensión y distribución del compromiso alveolar multifocal. Atelectasia parcial del lóbulo inferior derecho, en relación al derrame. No se observa neumotórax. Catéter yugular derecho con extremo distal en vena cava superior. Resto del examen sin nuevos hallazgos relevantes que consignar.